TC de tórax
Hallazgos: Tráquea y bronquios principales permeables y de calibre normal. En el parénquima se observan signos de una de enfermedad pulmonar intersticial que se caracteriza por áreas de aumento de densidad en vidrio esmerilado de distribución peribroncovascular y periférica que se distribuyen en ambos campos pulmonares, especialmente en las regiones medias. Se asocian algunas áreas de reticulado periférico y focos aislados de panalización y bronquiectasias por tracción en zonas posteriores de los lóbulos inferiores. En general los senos costofrénicos están relativamente respetados y algunas áreas de disminución de atenuación en el parénquima con aspecto de atrapamiento aéreo, lo que no es destacado. Al comparar con el examen anterior ha aumentado levemente el compromiso en vidrio esmerilado descrito. Nódulo de 11 mm en el segmento superior del lóbulo inferior derecho. Nódulo de 6 mm en el segmento posterior del lóbulo inferior derecho. Nódulo de 6 mm en el segmento anterior del lóbulo superior izquierdo. Dos nódulos de 7 y 5 mm en el segmento posterior del lóbulo inferior izquierdo. Al comparar con el estudio anterior. Al comparar con el estudio anterior estos nódulos estaban presentes e impresionan sin cambios significativos. Superficies pleurales normales. Grandes vasos de configuración y calibre conservado. Corazón de tamaño normal. Ateromatosis de arterias coronarias. No se observan linfonodos hiliares o mediastínicos aumentados de tamaño. Cambios post biopsia pulmonar en el pulmón derecho.
Impresión diagnóstica: Signos de enfermedad intersticial que ha progresado levemente al comparar con el estudio anterior. Sus características no son típicas de UIP. Nódulos pulmonares de aspecto tomográfico indeterminado, sin variaciones significativas. Ateromatosis de arterias coronarias.